Hallazgos:
Se obtiene contraste adecuado de la arteria pulmonar. No se observa defectos de llene en arterias pulmonares ni en sus ramas. Tronco de la arteria pulmonar de calibre normal. Corazón de tamaño conservado, sin derrame pericárdico. Relación VD/VI menor a 1. Campos pulmonares adecuadamente expandidos. Tráquea y bronquios principales permeables. No se identifica signos de derrame pleural. Glándula tiroides heterogénea, contornos globulosos con al menos tres imágenes nodulares de aproximadamente 13 mm la de mayor tamaño, dos de ellas con áreas de calcificación, lo que sugiere estudiar dirigidamente.

Impresión diagnóstica:
Examen negativo para TEP.